Tomografía computada de tórax

Hallazgos:
Vía aérea principal permeable. Engrosamiento septal liso difuso bilateral, de predominio en lóbulos superiores, asociado a leve engrosamiento peribroncovascular y algunas opacidades en vidrio esmerilado peribroncovasculares en el lóbulo superior derecho. No se identifica imágenes de condensación ni nódulos pulmonares sospechosos. No se observa derrame pleural. Corazón aumentado de tamaño a expensas de cavidades izquierdas. Pericardio sin alteraciones. Placas de ateroma calcificadas en arterias coronarias, aorta y vasos supraaórticos. El tronco de la arteria pulmonar mide 32 mm. Los restantes grandes vasos mediastínicos presentan calibre normal. Linfonodos mediastínicos prominentes, de morfología conservada. Esqueleto torácico sin lesiones infiltrativas. Fracturas de cuarto y quinto arco costales anteriores derechos no desplazadas, con signos de consolidación en evolución. Marcapasos bicameral en el plano subcutáneo pectoral izquierdo, con extremo distal de electrodos en aurícula y ventrículo derechos. Catéter venoso central yugular derecho con extremo distal en vena cava superior.

Impresión:
Signos de edema pulmonar. Dilatación del tronco de la arteria pulmonar. Ateromatosis calcificada aortocoronaria y de vasos supraaórticos. Cardiomegalia.